INFORME DE TC DE TÓRAX
HALLAZGOS: Tráquea y bronquios principales permeables. Grandes vasos de calibre y trayectos normales. Pulmones adecuadamente insuflados. Respecto a examen previo persisten nódulos espiculados: - 1 nódulo en segmento apical del lóbulo superior derecho. - 2 nódulos en segmento apicoposterior del lóbulo superior izquierdo. - 1 nódulo en el segmento lingular. - 1 nódulo en el segmento basal lateral del lóbulo inferior derecho. Todos ellos sin variaciones significativas con respecto a estudio previo. Las opacidades centrolobulillares y parchadas de vidrio esmerilado en el lóbulo superior derecho, descritas en examen previo, han desaparecido, persistiendo sólo la opacidad localizada a nivel paravertebral basal derecho, de menor tamaño. No se observa derrame pleural ni neumotórax. Corazón de tamaño conservado. Ateromatosis cálcica de aorta. No se observan linfonodos mediastínicos aumentados de tamaño. Hemangioma vertebral en el cuerpo vertebral de T12 sin cambios. Mastectomía radical derecha.
IMPRESIÓN: Múltiples nódulos pulmonares, sin variaciones significativas con respecto a estudio previo. Resolución de las imágenes en vidrio esmerilado descritas en examen previo.